Tomografía computada de tórax

Hallazgos:
Vía aérea principal permeable. Ascenso del hemidiafragma izquierdo. No se observa focos de condensación. Bandas atelectásicas del lóbulo inferior izquierdo. No se observa nódulos sospechosos. No se observa engrosamiento ni derrame pleural. Calcificaciones coronarias. Dilatación de la aurícula izquierda. Grandes vasos del mediastino de calibre normal, permeables. Ateromatosis cálcica aórtica y de troncos supraaórticos. No se identifica adenopatías mediastínicas. Fracturas costales bilaterales antiguas. Incurvación escoliótica torácica media de convexidad derecha. Pequeños nódulos tiroideos hipodensos. Hernia de Bochdalek derecha con contenido adiposo.

Impresión:
Cardiomegalia con signos de crecimiento de la aurícula izquierda. Ateromatosis cálcica aortocoronaria y de troncos supraaórticos.